HALLAZGOS:
Tráquea y bronquios principales permeables. Se han resuelto todos los focos de condensación descritos previamente, persistiendo en su lugar sólo algo de vidrio esmerilado, especialmente hacia las bases, con leve respeto subpleural. En ambos pulmones se identifica opacidades reticulares predominantemente periféricas, asociadas a bronquiectasias por tracción y quistes, con respeto subpleural en ambas bases. No se observa panal. Enfisema paraseptal leve y centrolobulillar moderado. No se observa nódulos pulmonares de carácter sospechoso. Sin derrame pleural ni neumotórax. Adenopatías hiliares derechas de hasta 12 mm no se observa adenopatías mediastínicas. Se han resuelto las adenopatías axilares. Corazón con leve mayor tamaño del las cámaras derechas. Grandes vasos mediastínicos de trayecto y calibre normal. Ateromatosis con placas parcialmente calcificadas en aorta. Cambios degenerativos en columna vertebral. No se observa lesiones infiltrativas en esqueleto torácico. Imagen nodular ovalada de 24 mm en el tejido adiposo subcutáneo de la región axilar derecha, con centro de menor densidad, que se extiende hacia la piel. Hernia hiatal por deslizamiento.

IMPRESIÓN DIAGNÓSTICA:
Resolución casi completa de los focos de condensación bilaterales. Signos de enfermedad pulmonar intersticial, con algunos elementos de fibrosis, con patrón indeterminado. Adenopatías hiliares derechas. Resolución de las adenopatías axilares. Enfisema pulmonar. Ateromatosis aórtica. Leve dilatación de cámaras cardíacas derechas. Pequeña hernia hiatal. Pequeña colección líquida subcutánea axilar derecha, de aspecto postquirúrgico.